Tomografía computada de tórax
Hallazgos: Examen técnicamente adecuado, con buena opacificación de la arteria pulmonar y sus ramas. No se observan defectos de llene categóricos en el árbol arterial pulmonar compatibles con trombos. Tronco de la arteria pulmonar de 28 mm de diámetro. Cámaras cardiacas de tamaño conservado, con relación VD/VI < 1. Grandes vasos mediastínicos sin alteraciones. No se observan linfonodos mediastínicos aumentados de tamaño. Superficies pleurales y pericardio sin alteraciones. Árbol traqueo-bronquial principal permeable. No se observan focos de condensación. Nódulo pulmonar solido de 4 mm en el segmento lateral del lóbulo medio (imagen 169, serie 6) de base cisural. Atelectasias subsegmentarias bi-basales Esqueleto torácico sin lesiones. En los segmentos visibles del abdomen destaca lesión de aspecto quística renal derecha de 7,3 cm.
Impresión diagnóstica: Examen sin evidencias de tromboembolismo pulmonar. Nódulo pulmonar lóbulo medio de aspecto benigno. Lesión de aspecto quística renal derecha.